DESCRIPCIÓN DE HALLAZGOS: No se observan defectos de línea en el tronco de la arteria pulmonar ni en sus principales ramas. Tronco de la arteria pulmonar de calibre normal, mide hasta 29 mm. Corazón de tamaño normal. Superficie pericárdica sin alteraciones. Grandes vasos mediastínicos de calibre y trayecto conservado. Derrame pleural derecho de moderada cuantía, sin signos de loculación. No se observa derrame pleural a izquierda. Árbol traqueobronquial principal permeable. Bandas atelectásicas basales derechas No se observa un foco de condensación, neumotórax ni nódulos sospechosos. Hígado de bordes nodulares con aumento de tamaño del lóbulo caudado. Ascitis en el espacio perihepático superior derecho y periesplénico.
IMPRESIÓN DIAGNÓSTICA: Examen sin evidencia de tromboembolismo pulmonar. Derrame pleural derecho de moderada cuantía. Bandas atelectásicas basales derechas. Signo de daño hepático crónico y ascitis